TC de tórax
Hallazgos: Opacidades reticulares subpleurales bibasales que puedes estar en contexto de hipoventilación. No se observan imágenes de condensación ni nódulos mayores a 4mm. Tampoco se observa derrame pleural ni neumotórax. Pequeños engrosamientos pleurales posteriores bilaterales. Pericardio sin alteraciones. Corazón de tamaño normal. Grandes vasos mediastínicos de trayecto y calibre normales. Placas calcificadas aorticas. No se observan linfonodos mediastínicos aumentados de tamaño. Linfonodos hiliar izquierdo y subaortico calcificados. Fracturas en 8, 9 y 10° arcos costales posteriores izquierdos. Hernia de Bochdalek derecha con contenido adiposo. Marcapasos en la zona pectoral izquierda con 2 electrodos continuos con sus extremos en aurícula y ventrículo derechos.
Impresión: Fracturas en 8, 9 y 10° arco costal posterior izquierdos. Hernia de Bochdalek a derecha.